TC de tórax
Hallazgos: Árbol tráqueo-bronquial principal permeable. Grandes vasos mediastínicos de trayecto y calibre normal, con placas de ateroma calcificadas en arco aortico, las que no generan estenosis significativa. Pulmones bien insuflados, sin sombras de condensación ni nódulos. No se observa derrame pleural. No se observa linfonodos mediastínicos aumentados de tamaño. Corazón de tamaño normal, con calcificaciones coronarias, no se observa derrame pericardico.
Impresión diagnóstica: Ateromatosis aortica. Calcificaciones vasculares coronarias.